DESCRIPCIÓN DE HALLAZGOS: Árbol traqueobronquial principal permeable. Aparición de nódulo sólido de 6mm, con área de vidrio esmerilado en su aspecto superior, localizado en segmento basal medial derecho, adyacente a ligamento pulmonar (Imagen 267 serie 1). Superficies pleurales y pericardio sin alteraciones. Corazón de tamaño normal. Placa de ateroma calcificada en rama descendente anterior de arteria coronaria izquierda. Grandes vasos mediastínicos de calibre conservado, permeables. Linfonodos mediastínicos de tamaño normal. No se identifican lesiones de aspecto infiltrativo en esqueleto torácico. Focos de enostosis en quinta costilla izquierda y posible lipoma en espesor de músculo serrato anterior derecho descritos en estudio previo, se observan sin cambios significativos.
IMPRESIÓN DIAGNÓSTICA: Nuevo nódulo sólido de 6 mm en lóbulo inferior derecho de reciente aparición. Ateromatosis coronaria.